Tomografía computada de tórax

Hallazgos:
La aorta torácica se observa dilatada y de pared irregular en todos sus segmentos, con la mayor dilatación en la aorta supradiafragmática. La aorta descendente proximal a nivel de T6 presenta un aneurisma sacular en su aspecto póstero lateral de 24 x 25 mm, con un cuello de 18 mm. mm.. Estenosis segmentaria de la arteria subclavia izquierda 8 mm de su origen, que se extiende por 33 mm, con paso filiforme del medio de contraste. Medidas de la aorta: Segmento Medida (mm) Anillo valvular aórtico 39 x 30 Porción sinusal 41 x 42 Unión sino-tubular 34 x 35 Aorta ascendente proximal 44 x 46 Aorta ascendente distal 40 x 41 Arco aórtico transverso 44 x 42 Arco aórtico distal 34 x 35 Istmo 34 x 35 Aorta descendente 40 x 43 Aorta supradiafragmática 57 x 43 Tronco de la arteria pulmonar de 23 mm de diámetro. Corazón de tamaño normal. Linfonodos mediastínicos de tamaño normal. Superficies pleurales y pericardio sin alteraciones. Árbol traqueo-bronquial principal permeable. Pulmones adecuadamente insuflados, sin imágenes de condensación ni nódulos. Esqueleto torácico sin lesiones. Anquilosis de la articulación costo vertebral de T9 derecha.

Impresión diagnóstica:
Aneurisma de la aorta torácica con extensión infradiafragmática. Aneurisma sacular de la aorta descendente proximal. Estenosis significativa de la arteria subclavia izquierda proximal.